TC de tórax

Hallazgos:
Traquea y bronquios permeables, con signos de lobectomía parcial inferior derecha, con preservación del segmento superior del lóbulo inferior y del lóbulo medio. Se identifican elementos de anastomosis a nivel bronquial derecho. Dos nódulos calcificados en el lóbulo superior izquierdo, sin variaciones respecto a tamaño y morfología, en comparación con estudio previo. La opacidad mal definida a nivel de la língula descrita en estudio previo no se visualiza en este estudio. Nódulo calcificado paravertebral izquierdo. No se identifican condensaciones ni formaciones nodulares sugerentes de diseminación. Se identifica sin alteraciones la vena superior derecha y parte de la vena pulmonar superior izquierda, observándose un tercer aporte venoso de trayecto retrobronquial derecho como variante anatómica. A izquierda no se identifican alteraciones de los vasos venosos ni arteriales. Aorta elongada, con múltiples calcificaciones a nivel de aorta ascendente, callado y descendente. No se observan signos de TEP actual. Corazón de tamaño conservado. No se identifica derrame pericárdico ni derrame pleural. Han aparecido adenopatías paracardiacas y en la cadena mamaria derecha pequeñas que no estaban presentes en estudio previo. Linfonodo retrocrural de 8 mm de diámetro menor, sin cambios. Signos de espondilosis dorsal. Pequeño nódulo tiroideo izquierdo. Masa hepática en el segmento IV que mide hasta 6.5 cm, de estructura heterogénea con uso de contraste que no estaba presente en estudio anterior.

Impresión diagnóstica:
Signos de lobectomía inferior derecha. Nódulos pulmonares calcificados sin cambios respecto a examen previo. Adenopatías paracardiacas y en la cadena mamaria derecha. Masa hepática compatible con una metástasis.